Tomografía computada de tórax

Descripción de hallazgos:
Árbol tráqueo-bronquial principal permeable. Atelectasia de los segmentos apical y posterior del LSD, y de todo el LID, con algunas zonas con broncograma aéreo. Disminución del volumen del lóbulo inferior izquierdo. No se identifican nódulos. Extenso derrame pleural derecho sin realce ni nódulos pleurales. Grandes vasos mediastínicos de trayecto normal. Aumento del calibre de la arteria pulmonar, que mide 30 mm en el tronco. Calcificaciones parietales aórticas, de la válvula aortica y las arterias coronarias. Corazón de tamaño aumentado. Derrame pericárdico. Linfonodo con centro hipodenso del tejido adiposo epipericárdico, mide 22 mm.

Impresión:
Adenopatía paracardiaca derecha sospechosa de lesión neoplásica. Extenso derrame pleural derecho con atelectasias pasivas del LSD y LSI. Calcificaciones parietales aórticas y coronarias.